TC de tórax

Hallazgos:
Tráquea y bronquios principales permeables. Numerosas opacidades nodulares de relleno alveolar en ambos campos, la mayoría con halo en vidrio esmerilado, siendo la lesión de mayor tamaño con imagen en segmento apical posterior del lóbulo superior izquierdo que contacta la cisura. No se demostró lesiones pulmonares cavitadas. Corazón y vasos mediastínicos de calibre y trayecto normal. Presencia de adenopatías paratraqueales, subcarinales y en ambos hilios. Moderada calcificación de arterias coronarias y arco aórtico. Vía venosa derecha con extremo distal en vena cava superior. Derrame pleural bilateral de escasa cuantía. No observo alteraciones del pericardio.

Impresión diagnóstica:
Patrón pulmonar descrita compatible con neumonía multifocal, de características muy sugerentes de infección por hongos de tipo angioinvasiva. Ateromatosis aortocoronaria. Leve derrame pleural.